INFORME DE TC DE TÓRAX

HALLAZGOS:
Vía aérea principal permeable. Secreciones en bronquios fuentes y contenido endobronquial nodular para el lóbulo inferior izquierdo. Algunas bronquiectasias cilíndricas bibasales, engrosamiento parietal bronquial difuso y bronquiectasias por tracción periféricas de los lóbulos inferiores. No se observa panal. Enfisema pulmonar paraseptal sustancial y centrolobulillar leve. Focos de vidrio esmerilado bilaterales peribroncovasculares en el lóbulo superior izquierdo, periférico en el lóbulo superior derecho y subpleurales bibasales. Masa pulmonar periférica hipodensa en el segmento anterior del lóbulo superior izquierdo de aproximadamente 40 mm, en contacto con la pleura parietal y con extensión peribroncovascular. Se asocia a una masa sólida lobulada hipodensa hiliar y mediastínica ipsilateral, que envuelve y disminuye el calibre de las estructuras vasculares para el LSI, se extiende al tejido adiposo mediastínico, contactando la aorta ascendente y la rama izquierda de la arteria pulmonar, así como el arco aórtico proximal. Pequeños focos de condensación nodulares subpleurales en los segmentos apicoposterior de lóbulo superior izquierdo y superior del lóbulo inferior derecho de hasta 13 mm. Dos nódulos sólidos de 12 y 8 mm en el segmento medial del lóbulo medio. Adenopatías de centro hipodenso subcarinal de 25 mm e hiliar derecha de 14 mm. No se observa derrame pleural. Grandes vasos mediastínicos permeables. Placas de ateroma parcialmente calcificadas parietales aórticas, con placas hipodensas de superficie irregular en aorta descendente proximal. Leve dilatación de arterias bronquiales. Corazón con dilatación de la cavidad derechas. No se observa derrame pericárdico. Lesión focal hepática polilobulada de aproximadamente 61 mm en el segmento VII. Sin lesiones óseas de carácter agresivo. Costilla cervical bilateral, como variante anatómica.

IMPRESIÓN:
Masa pulmonar de lóbulo superior izquierdo y masa hiliar y mediastínica ipsilateral, de aspecto neoplásico. Adenopatías subcarinal e hiliar derecha. Nódulos pulmonares bilaterales de naturaleza indeterminada. Enfisema pulmonar y signos de enfermedad pulmonar difusa con algunos elementos de fibrosis. Vidrio esmerilado bilateral, pudiera ser inflamatorio o estar en el contexto de enfermedad intersticial. Ateromatosis aortocoronaria. Lesión focal hepática no caracterizable en este estudio.